Informe de TC de tórax

Descripción de hallazgos:
Árbol traqueo-bronquial principal permeable. En el pulmón izquierdo, en el segmento lingular inferior se identifica nódulo mixto con componente sólido y área de vidrio esmerilado perilesional, de bordes espiculados, que mide 23 mm de eje mayor, y que se asocia a retracción del bronquio segmentario y retracción de la pleura visceral a ese nivel. En el segmento lateral del lóbulo medio, se identifican dos nódulos de 4.4mm de bordes mal definidos, algo lobulados, de aspecto indeterminado.. Nódulo subpleural de 2.7mm, en el segmento superior del lóbulo inferior derecho de características indeterminadas. Imagen cálcica de 3mm en el parénquima pulmonar en el segmento basal lateral del lóbulo inferior derecho. Superficies pleurales y pericardio sin alteraciones. Corazón de tamaño normal. Grandes vasos mediastínicos de trayecto y calibre normales. Calcificación parietal del aorta ascendente. No se observan linfonodos mediastínicos aumentados de tamaño. Esqueleto torácico sin lesiones traumáticas ni infiltrativas evidentes.

Impresión:
Nódulo lingular inferior de características sospechosas, se sugiere controlar. Múltiples nódulos derechos, de características indeterminadas.